Informe de TC de tórax

Hallazgos:
Árbol traqueobronquial principal permeable. Múltiples focos de vidrio esmerilado bilaterales, parcheados, con distribución de predominio periférica y algunos con morfología redondedada, en todos los lóbulos pulmonares. No se observan nódulos pulmonares de aspecto sospechoso. Superficies pleurales y pericardio sin alteraciones. Corazón de tamaño normal. Grandes vasos mediastínicos de trayecto de calibre normal. Ateromatosis aórtica No se identifican linfonodos mediastínicos mayores de 10 mm. No se observan lesiones óseas de aspecto todo agresivo.

Impresión:
Múltiples focos de vidrio esmerilado bilaterales, con patrón clínico para COVID. Ateromatosis aórtica